Hallazgos:
Se logra adecuado contraste a nivel de arteria pulmonar y ramas segmentarias. No se observa defectos de llene arterial sugerentes de trombos en arterial pulmonar principal ni sus ramas. Arteria pulmonar a nivel de la bifurcación de calibre normal, mide 23 mm Cámaras cardiacas de tamaño normal, sin desviación de septo y con relación VD/VI menor a 1. Árbol tráqueo-bronquial principal permeable. Restantes vasos mediastínicos de trayecto y calibre normales. No se observan imágenes de condensación ni nódulos pulmonares sospechosos. No se identifica derrame pleural ni pericárdico. No se observan adenopatías mediastinicas No se identifica lesiones óseas torácicas destructivas

Impresión:
Examen sin evidencias de tromboembolismo pulmonar.